Hallazgos: Árbol traqueo bronquial principal permeable. Moderado enfisema de predominio centrolobulillar mayor en lóbulos superiores. Algunas atelectasias subsegmentaria bibasales. No se identifican focos de condensación ni nódulos. No se identifica neumotórax, derrame pleural ni pericárdico. Corazón de tamaño normal. Grandes vasos mediastínicos de trayecto y calibre normal con ateromatosis aórtica y de tronco supra-aórticos. No se identifican linfonodos mediastínicos aumentados de tamaño. No se observan evidentes lesiones óseas. Cambios degenerativos en cuerpos vertebrales dorsolumbares.
Impresión: Examen sin evidencias de diseminación pulmonar de enfermedad de base. Enfisema pulmonar moderado.